Informe de TC de tórax
Hallazgos: Árbol tráqueo-bronquial principal permeable. Pequeño foco de vidrio esmerilado en el segmento medial del lóbulo inferior derecho. Mínimo retículo intralobulillar y engrosamiento septal subpleural en lóbulo medio y lóbulo inferior derecho. Pequeño nódulo pulmonar subpleural de 3 mm en el segmento superior del lóbulo inferior derecho (imagen 159), sin cambios. No han aparecido otros nódulos pulmonares. Pleura sin alteraciones. Corazón de tamaño normal. Pericardio sin alteraciones. Grandes vasos mediastínicos de trayecto y calibre normal. Calcificaciones en arco aórtico y aorta descendente. No se observa linfonodos mediastínicos aumentados de tamaño. Reservorio en región pectoral derecha con catéter con extremo distal en vena cava superior. Esqueleto torácico sin lesiones destructivas.
Impresión diagnóstica: Pequeño nódulo pulmonar del lóbulo inferior derecho, sin cambios. Mínimo retículo pulmonar derecho, compatible con enfermedad intersticial inicial. Ateromatosis aórtica.